Tomografía computada de tórax
Antecedentes: NAVM Se cuenta con Angiotac de 22 de febrero de 2019.
Hallazgos: Artefacto de movimiento e hipoinsuflación. Leve mejor insuflación, aunque persiste ascenso del hemidiafragma derecho. Tráquea permeable. Cánula de traqueostomía bien ubicada. Bronquio fuente y bronquios segmentarios principales izquierdos permeables. En árbol bronquial a derecha se ha retirado el stent del bronquio interlobar derecho, observándose disminución del calibre luminal y obstrucción distal de algunos bronquios segmentarios. Atelectasia completa del lóbulo inferior derecho y parcial del lóbulo medio. No se han agregado imágenes de condensación. Leve engrosamiento liso de los septos de aspecto congestivo, menor respecto a estudio previo. Tronco de la arteria pulmonar de 29 mm. Corazón aumentado tamaño. Calcificaciones coronarias. Aorta torácica con leve dilatación y elongación del segmento descendente hasta 33 mm, presenta leve a moderada calcificación parietal. Adenopatía hiliar izquierda de 14 mm, de mayor tamaño. Leve derrame pleural bilateral, que ha disminuido discretamente. Pericardio sin derrame. Esqueleto torácico sin lesiones agresivas evidentes. Fractura con aplastamiento de los cuerpos vertebrales sin cambios. Bocio multinodular con extensión intratorácica, sin variación significativa. Sonda enteral avanzada infradiafragmática. Vía venosa epicutáneo derecha, con extremo distal del catéter en vena braquiocefálica derecha. Lesión de estirpe lipomatosa de la pared toracoabdominal derecha, sin cambios. Incidentalmente se observa dilatación de la vesícula biliar, con líquido y cambios inflamatorios perivesiculares.
Impresión diagnóstica: Signos de congestión pulmonar, que han disminuido. Diminución del lumen del bronquio interlobar derecho, con atelectasia del lóbulo inferior derecho y parcial del lóbulo medio. Cardiomegalia. Leve derrame pleural bilateral, de discreta menor cuantía. Ateromatosis aortocoronaria y de vasos supraaórticos. Bocio nodular con extensión intratorácica, sin cambios. Dilatación vesicular asociada cambios inflamatorios perivesiculares, que se sugiere evaluar con ecografía.